Hallazgos:
Tráquea y bronquio fuentes permeables. Grandes vasos mediastínicos de calibre y trayecto conservado. Pulmones bien insuflados, sin condensaciones. Opacidad nodular de 4 mm en el segmento anterior del LSD y nódulo de 2 mm en el segmento basal posterior del LII: No se observa derrame pleural ni neumotórax. Corazón de tamaño conservado. Pericardio sin alteraciones. No se observa linfonodos mediastínicos aumentados de tamaño.

Impresión diagnóstica:
Dos pequeños nódulos pulmonares de naturaleza indeterminada